TOMOGRAFÍA COMPUTADA DE TÓRAX
HALLAZGOS: Arbol traqueobronquial principal permeable. Grandes vasos mediastínicos de trayecto y calibre normal. Pulmones bien insuflados, sin imagen de condensación. Pequeños nódulos bilaterales de 3 mm sin variaciones respecto a exámenes previos (desde el 28/02/2009). Finas bronquiectasias periféricas del lóbulo medio. No se observan linfonodos mediastínicos aumentados de tamaño. Adenopatías axilares bilaterales sin cambios respecto a examen previo. No se observa derrame pleural. Corazón de tamaño normal. No se observa derrame pericárdico.
IMPRESIÓN: Pequeños nódulos pulmonares estables, de aspecto benigno. Adenopatías axilares bilaterales sin variaciones respecto a estudios previos.